TC de tórax

Descripción de hallazgos:
Arteria pulmonar adecuadamente contrastada, de calibre normal. No se observan defectos de llene sugerentes de tromboembolismo pulmonar. Aorta permeable, de calibre conservado. Corazón de tamaño normal. Relación VD-VI menor de 1. Tráquea y bronquios principales permeables. No se observan adenopatías mediastínicas. No se observan condensaciones ni masas pulmonares. No se observa derrame pleural.

Impresión diagnóstica:
Examen negativo para tromboembolismo pulmonar actual.